TC DE TÓRAX
DESCRIPCIÓN DE HALLAZGOS: Árbol tráqueo-bronquial principal permeable. Grandes vasos mediastínicos de trayecto y calibre normal. Placas de ateroma calcificadas en el arco aortico. Pulmones bien insuflados, sin sombras de condensación ni nódulos. Áreas de reticulado intralobulillar, bronquiectasias y bronquiolectasias por tracción y vidrio esmerilado, de predominio subpleural y basal, con algunas áreas de panalización. Se observa discreta progresión respecto a examen previo, en especial aparición de panalización. No se observa derrame pleural. Linfonodos mediastínicos y paraesofágico superior, sin cambios respecto a examen previo. Corazón de tamaño normal.
IMPRESIÓN: Enfermedad pulmonar intersticial con elementos de fibrosis, con discreto mayor compromiso respecto a examen previo. Ateromatosis calcica aórtica.